Hallazgos: Se obtiene contraste adecuado de la arteria pulmonar y sus ramas. No se observa defectos de llenado sugerentes de trombo hasta ramas segmentarias. Cámaras cardiacas de tamaño normal. Relación VD/VI menor de 1. Hipertrofia de las paredes del ventrículo izquierdo. Derrame pericardico de moderada cuantía, con discreto aumento de grosor del pericardio. Árbol tráqueo-bronquial principal permeable. Grandes vasos mediastínicos de trayecto y calibre normal. Placas calcificadas en las paredes aorticas. Derrame pleural bilateral de cuantía moderada. Atelectasia pasiva en los lóbulos inferiores, secundario al derrame pleural. No se observa linfonodos mediastínicos aumentados de tamaño.
Impresión: Examen negativo para tromboembolismo pulmonar. Derrame pleural bilateral Derrame pericárdico